TC de tórax
Hallazgos: Tráquea y bronquios principales permeables. Acúmulo de secreciones en pared posterior de la tráquea y bronquio fuente derecho. Grandes vasos mediastínicos de trayecto conservado . Leve dilatación del tronco de la arteria pulmonar, mide 34 mm. Calcificaciones parietales de aorta. Calcificaciones en el plano valvular aórtico. Imágenes aisladas de enfisema centrolobulillar. Dos nódulos pulmonares solidos en segmento superior de lóbulo inferior izquierdo, de hasta 6,1 mm, con características de linfonodo intrapulmonar (imagen 122 y 136). No se observa derrame pleural. No se observa linfonodos mediastínicos ni hiliares aumentados de tamaño. Corazón de tamaño normal. Pericardio fino. . Diminución difusa de los coeficientes de atenuación del hígado. Espondilosis dorsal severa. Imagen densa en lumen de vesícula biliar, que podría corresponder a litiasis, estudiar dirigido.
Impresión: Leve enfisema Ateromatosis aortica. Esclerosis calcificada valvular aórtica Dilatación del tronco de la arteria pulmonar. Esteatosis hepática Imagen densa en lumen de vesícula biliar, que podría corresponder a litiasis, estudiar dirigido.